Hallazgos: Árbol tráqueo-bronquial principal permeable. Grandes vasos mediastínicos de trayecto normal. Aumento del diámetro de la arteria pulmonar, a nivel del tronco es de 3.5cm. Corazón de tamaño normal. Hiperdensidad relativa del tabique IV, sugerente de anemia. Pulmones bien insuflados, sin sombras de condensación. Pequeñas estructuras cistoideas, de aspecto simple, a ambos lados, con contenido aéreo, la mayor de 15mm. No se observa derrame pleural, tampoco neumotórax. Aumento de volumen tiroideo, con componente intratoraxico y nódulo de 13mm en el lóbulo derecho. Fractura del aspecto lateral del octavo arco costal derecho y del aspecto posterior de los arcos noveno y décimo, de este lado, sin observar desplazamiento ni angulación significativos.